Informe de TC de tórax
Hallazgos: Árbol tráqueo-bronquial principal permeable. Grandes vasos mediastínicos de trayecto y calibre normal. Calcificaciones parietales aorticas. Pulmones bien insuflados, sin sombras de condensación.. En el lobulo superior izquierdo se observa al menos cuatro nódulos calcificados, el mayor de ellos de aproximadamente 11 mm de diámetro. En el lobulo superior derecho se observa también bandas parenquimatosas calcificadas de aspecto cicatricial y una imagen quistica en el vértice de 12 mm, de contorno interno liso, rodeada en su polo superior por tejido adiposo extrapleural traccionado. Densidades intralobulillares reticulares e irregulares en la periferia del lóbulo medio y lóbulo inferior derecho, con algunas bronquioloectasias por tracción lo que sugiere fibrosis. No se observa derrame pleural. No se observa linfonodos mediastínicos aumentados de tamaño. Corazón de tamaño normal.
Impresión: Lesiones de aspecto residual en ambos lóbulos superiores.